Tomografía computada de tórax

Descripción de hallazgos:
El estudio limitado por artefacto de movimiento respiratorio. Pulmones hipoinsuflados, opacidad basal posterior en vidrio esmerilado atribuible. Arbol tráqueo bronquial principal visible, permeable. No se observan imágenes de condensación. No se observan nódulos mayores a 5 mm. Corazón de tamaño aumentado. Grandes vasos mediastínicos de calibre y trayecto conservado. Placas calcificadas parietales aórticas. No se observan linfonodos aumentados de tamaño en el mediastino. No se observa lesiones óseas destructivas en el esqueleto torácico. Espondilosis dorsal multisegmentaria. Pequeña hernia hiatal. Tiroides heterogénea, con nódulos hipodensos bilaterales, el de mayor tamaño en el lóbulo derecho, mide 9 mm.

Impresión diagnóstica:
No se demostró diseminación torácica. Cardiomegalia. Ateromatosis aórtica. Nódulos tiroideos.